Tomografía computada de tórax
Hallazgos: Han aparecido áreas de atenuación en vidrio esmerilado en el lobulo medio y en el segmento anterior del lobulo superior derecho. Ha aumentado la panalización en ambos lóbulos inferiores y el compromiso reticular periférico en el lobulo superior izquierdo. No se observa derrame pleural. Árbol tráqueo-bronquial principal permeable. Grandes vasos mediastínicos de trayecto y calibre normal. No se observa linfonodos mediastínicos aumentados de tamaño. Corazón de tamaño normal. Abundantes placas calcificadas en las paredes aorticas. Calcificaciones en el plano de la válvula aórtica y mitral.
Impresión diagnóstica: Control de neumonia linfoídea intersticial con aumento del compromiso pulmonar.